Hallazgos: Examen técnicamente adecuado, con buena opacificación de la arteria pulmonar y sus ramas. Defectos de llene en bifurcación de arteria pulmonar derecha, con extensión a ramas segmentarias para el LSD y LID, sin cambios. Ha aparecido un defecto de llene la arteria para el LSI, persistiendo los ya conocidos en la bifurcación de la arteria pulmonar izquierda con extensión a la língula y ramas segmentarias del LII. Aorta y Tronco de la arteria pulmonar de calibre normal (22 mm). Corazón de tamaño normal, con relación VD/VI < 1. Persiste leve derrame pericárdico. Reflujo del medio de contraste hasta las venas hepáticas (grado IV según escala de Groves). No se observa adenopatías mediastínicas. Derrame pleural bilateral de menor cuantía, laminar a derecha y leve a izquierda, con atelectasia pasiva de lóbulos inferiores. Atelectasias subsegmentarias bibasales, sin cambios. Resto del examen sin variaciones significativas.
Impresión: Tromboembolismo pulmonar bilateral sin signos de sobrecarga cardiaca derecha, sin cambios significativos. Derrame pleural bilateral de menor cuantía. Atelectasias bibasales.